Hallazgos: Examen técnicamente adecuado, con buena opacificación de la arteria pulmonar y sus ramas. No se observan defectos de llene en el árbol arterial pulmonar compatibles con trombos. Tronco de la arteria pulmonar de 29 mm de diámetro. Cámaras cardiacas de tamaño aumentado, con relación VD/VI < 1. Grandes vasos mediastínicos sin alteraciones. No se observan linfonodos mediastínicos aumentados de tamaño. No se observa derrame pericárdico. Árbol traqueo-bronquial principal permeable. Pulmones hipoinsuflados, con múltiples focos parchados de aumento de la densidad en vidrio esmerilado, de predominio en los segmentos anteriores de los lóbulos superiores. Atelectasia basal derecha. Derrame pleural de leve - moderada cuantía a derecha. Fractura en el arco costal anterior de las costillas 2 a la 6 derechas.
Impresión diagnóstica: Examen negativo para TEP. Focos de aumento de la densidad del parénquima pulmonar de ambos lóbulos superiores en vidrio esmerilado que dentro de sus etiologias puede considerar origen inflamatorio - Infeccioso siendo menos probable congestión o focos de hemorragia alveolar. Derrame pleural derecho de leve a moderada cuantía que determina atelectasia basal derecha. Fractura a en el aspecto anterior de las costillas 2 a la 6 derechas.